Informe de TC de tórax
Descripción de hallazgos: Árbol traqueo-bronquial principal permeable. Pulmones adecuadamente insuflados, imágenes de condensación a los segmentos apical y ápico posterior asociado a algunas tenues imágenes de árbol en brote adyacentes, bandas atelectásicas basales izquierdas. Leve derrame pleural izquierdo. Corazón de tamaño normal. Leve derrame pericárdico. Grandes vasos mediastínicos de trayecto y calibre normales. Se identifican adenopatías con centro hipodenso y realce en anillo, prevasculares, paratraqueales inferiores, subaórticos, paraaórticas, subcarinales e hiliares, la de mayor tamaño mide 25 mm. Espondilosis dorsal. Defectos de llene ramas segmentarias de arteria pulmonar para lóbulo inferior derecho.
Impresión diagnóstica: Defectos de llene ramas segmentarias de arteria pulmonar para lóbulo inferior derecho. Evaluar con Angiotac de estimarse necesario. Imágenes de condensación en los segmentos apical y ápico posterior, con imágenes de árbol en brote, asociado a adenopatías de centro hipodenso que plantea como primera posibilidad diagnóstica una TBC. Leve derrame pleural y pericárdico.